TC de tórax

Hallazgos:
Vía aérea principal permeable. No se observa focos de condensación. Persiste un nódulo sólido de 5 mm en el segmento lateral del lóbulo medio sin cambios significativos. No han aparecido nuevos nódulos. Grandes vasos mediastínicos permeables y de calibre normal. Corazón de tamaño normal. Linfonodos mediastínicos de tamaño normal. Esqueleto torácico sin lesiones destructivas.

Impresión:
Nódulo pulmonar sólido en lóbulo medio sin cambios con respecto a control previo.